TC DE TÓRAX
ANTECEDENTES CLÍNICOS: Tumor pancreático.
DESCRIPCIÓN DE HALLAZGOS: Tráquea y bronquios permeables. No se observan focos de condensación. Nódulo de 3 mm en el lóbulo superior derecho (imagen 97). Opacidad triangular benigna en el segmento anterior del lóbulo superior derecho (imagen 130). No se observa derrame pleural. Arteria pulmonar de calibre conservado. Aorta torácica de trayecto y calibre normal. Escasas placas de calcio en la pared aórtica. Corazón de tamaño normal. No se observan adenopatías mediastínicas o hiliares. Linfonodos cervicales inferiores y axilares normales. Estructura ósea sin lesiones destructivas o infiltrativas.
IMPRESIÓN: Pequeño nódulo pulmonar superior derecho inespecífico, con mayor probabilidad un hallazgo benigno.